TC de tórax
Descripción de hallazgos: Árbol traqueo-bronquial principal permeable. Pulmones con imágenes de relleno alveolar y áreas de vidrio esmerilado basales izquierdas en relación a fracturas costales. Áreas de retículo zonas declive que puede estar dado por fenómenos hipoventilatorios. Bandas atelectásicas bibasales. Leve enfisema pulmonar centrolobulillar y paraseptal de predominio en lóbulos superiores. Leve neumotórax izquierdo. Tubo de pleurostomía ingresando por pared torácica izquierda con extremo distal a nivel del tercio superior del hemitórax por medial. Leve derrame pleural izquierdo con densidad aumentada, de aspecto hemático. Placas pleurales calcificadas bibasales. Corazón de tamaño normal. No se observa derrame pericárdico. Calcificaciones coronarias. Grandes vasos mediastínicos de trayecto y calibre normales. Ateromatosis calcificada aórtica y de vasos supraaórticos. No se observan linfonodos mediastínicos aumentados de tamaño. Fracturas en el aspecto lateral del 6°, 7°, 8° y 9° arco costal izquierdo, está última levemente desplazada, fracturas en el arco posterior de las 10° y 11° costillas ipsilaterales, levemente desplazadas. Moderado enfisema subcutáneo a dorso lumbar izquierdo.
Impresión: Focos de relleno alveolar y áreas de vidrio esmerilado basal izquierda que por estar en contexto de contusión pulmonar. Se sugiere control evolutivo. Leve hemoneumotórax izquierdo, con tubo pleural. Fracturas costales en el aspecto lateral y posterior de los arcos 6º a 11°. Leve enfisema pulmonar bilateral. Placas pleurales calcificadas que puede estar en contexto de enfermedad por exposición a asbesto. Ateromatosis calcificada aórtica de vasos supraaórticos y coronaria.